INFORME DE TC DE TÓRAX
HALLAZGOS: Tráquea y árbol bronquial principal permeables. Pulmones adecuadamente insuflados, sin imágenes de condensación, ni nódulos sospechosos. Atelectasias en banda basales izquierdas. Trazas de enfisema centrolobulillar en el lóbulo superior derecho. No se observa derrame pleural ni neumotórax. Corazón de tamaño normal, con electrodos de marcapasos en VD. No se observa derrame pericárdico. Ateromatosis calcificada de la aorta, vasos supraaórticos, coronarias y plano valvular aórtico. Leve dilatación del tronco de arteria pulmonar, mide 31 mm. Linfonodos mediastínicos e hiliares prominentes, el mayor, paratraqueal inferior derecho, mide 10 mm. No se identifican lesiones óseas de aspecto agresivo. Marcapasos implantado en región infraclavicular izquierda. Nódulo mamario derecho de 15 mm. Nódulo tiroideo izquierdo.
IMPRESIÓN: Trazas de enfisema pulmonar centrolobulillar. Atelectasias en banda del lóbulo inferior izquierdo. Leve dilatación del tronco de la arteria pulmonar. Ateromatosis calcificada aorto- coronaria, de vasos supraaórticos y plano valvular aórtico. Nódulo mamario derecho. Nódulo tiroideo izquierdo.